Tomografía computada de tórax

Hallazgos:
Árbol traqueo-bronquial principal permeable, con algunos fenómenos de impactación mucosa periféricos. Leve dilatación bronquial en los lóbulos inferiores. Pulmones sin imágenes de condensación. Algunas opacidades reticulares periosteofíticas basales derechas. Pequeños nódulos pulmonares sólidos de hasta 4 mm en lóbulos superiores. Superficies pleurales y pericardio sin alteraciones. Corazón de tamaño normal. Grandes vasos mediastínicos de trayecto y calibre normales. Placas de ateroma parcialmente calcificadas aortocoronarias y de troncos supraaórticos. Algunos linfonodos aortopulmonares y subcarinales de hasta 9 mm. Menor densidad ósea del esqueleto óseo torácico, sin lesiones infiltrativas evidentes. Elementos de osteosíntesis en la cabeza humeral derecha. Secuelas de fracturas costales.

Impresión diagnóstica:
Pequeños nódulos pulmonares de naturaleza indeterminada. Ateromatosis aortocoronaria y de troncos supraaórticos. Bronquiectasias bibasales.